Informe de TC de tórax

Hallazgos:
Árbol traqueo bronquial principal permeable. En parénquima pulmonar no reconozco nódulo, áreas de condensación ni masas pulmonares, tampoco hay signos de compromiso de intersticial. Granuloma calcificado de 4 mm en el lóbulo superior derecho, sin variaciones respecto a control previo. En el mediastino no se reconoce adenopatías, aorta y arteria pulmonar de calibre normal, imagen compatible con un origen anómalo de arteria coronaria derecha del seno de Valsalva izquierdo. Persiste tiroides aumentado de tamaño, de aspecto multinodular, con calcificaciones en lóbulo derecho.

Impresión diagnóstica:
Sin evidencias de diseminación torácica de su enfermedad de base. Anomalía coronaria. Bocio multinodular.